TC de tórax

Descripción de hallazgos:
Árbol traqueo-bronquial principal permeable. Pulmones adecuadamente insuflados, sin imágenes de condensación ni nódulos. Mínimas bandas atelectásicas subsegmentarias bibasales. Superficies pleurales y pericardio sin alteraciones. En el presente examen ya no se observa el cuerpo extraño del esófago proximal presente en examen de febrero 2015. Corazón de tamaño normal. Grandes vasos mediastínicos sin alteraciones evidentes. No se observan linfonodos mediastínicos aumentados de tamaño. A nivel del flanco izquierdo se observa una imagen con aspecto de cuerpo extraño, densa, de 23 mm, en relación a asas de yeyuno. No se observa neumoperitoneo en los cortes de abdomen disponibles. Esqueleto torácico sin lesiones traumáticas ni infiltrativas evidentes.

Impresión:
TC Tórax sin hallazgos patológicos para consignar. Imagen con aspecto de cuerpo extraño intraabdominal en el flanco izquierdo, en relación a asas de yeyuno. En caso de estimarse necesario se sugiere complementar examen con TC de abdomen y pelvis.